Descripción de hallazgos:
Árbol traqueobronquial principal permeable. Tenues opacidades nodulares centrolobulillares superiores, inespecíficas. Nódulo calcificado de 5 mm en unión de los segmentos basales lateral y posterior de lóbulo inferior derecho. Nódulo de 4 mm poligonal paracisural izquierdo compatible con linfonodo. No se observan otros nódulos mayores a 4 mm ni focos de condensación. Bandas atelectásicas en lobo medio, segmento anterior del lobo superior izquierdo y en segmentos basales posteriores bilaterales. Leve enfisema paraseptal en lóbulos superiores. Superficies pleurales y pericardio sin alteraciones. Corazón de tamaño normal. Grandes vasos mediastínicos de trayecto y calibre normales. Leve ateromatosis en arco aórtico. No se observan linfonodos aumentados de tamaño. Pequeña hernia hiatal con aparente engrosamiento del esófago distal. Esqueleto torácico sin lesiones de aspecto agresivo. Foco de enostosis de 5 mm en cabeza humeral derecha.

Impresión:
Leve enfisema paraseptal. Bandas atelectásicas subsegmentarias basales. Pequeña hernia hiatal con dudoso engrosamiento del esófago distal. Se sugiere estudio dirigido si clínicamente se justifica.